Informe de TC de tórax

Hallazgos:
Tráquea y bronquios permeables, de calibre normal. Parénquima pulmonar sin focos de condensación ni nódulos sospechosos. Superficies pleurales normales, sin derrame. Corazón y grandes vasos sin cambios. Vía venosa con extremo en vena cava superior. No se observan signos de trombosis. Linfonodo paratraqueal superior izquierdo y paracardíaco descritos previamente, sin cambios. No se observan lesiones óseas.

Impresión:
Examen sin cambios al comparar con estudio previo.